Tomografía computada de tórax

Descripción de hallazgos:
Aquel nódulo visible en el aspecto más inferior del lóbulo medio persiste de similares características, mide 4 mm. Nódulo para cisural del lóbulo medio, mide 2 - 3 mm. En el segmento basal posterior del lóbulo inferior derecho, nódulo de 5 mm. En el pulmón izquierdo persiste un nódulo de 3 mm en segmento antero medial del lóbulo inferior. Bandas atelectásicas en el lóbulo inferior izquierdo y língula. Asa intestinal ascendida de similares características que en estudio previo. Grandes vasos mediastínicos de calibre y trayecto conservado. Corazón de tamaño normal, no hay alteraciones pericárdicas.

Impresión:
Control de nódulos pulmonares, que no han variado significativamente respecto a estudio previo.